TC DE TÓRAX
DESCRIPCIÓN DE HALLAZGOS: Árbol traqueo-bronquial principal permeable. Cambios postquirúrgicos de lobectomía media. Algunos septos periféricos segmento basal lateral del lóbulo inferior derecho que puede ser de origen postquirúrgico. No se observa focos de condensación ni nódulos sospechosos. Se ha resuelto el derrame pleural derecho. Pericardio sin alteraciones. Corazón de tamaño normal. Grandes vasos mediastínicos de trayecto y calibre normales. No se observa linfonodos mediastínicos aumentados de tamaño. Los linfonodos paratraqueales superiores derechos persisten de similar tamaño. Esqueleto torácico sin lesiones traumáticas ni infiltrativas evidentes. No han variado los focos escleróticos en sexto y séptimo arcos costales derechos. Pequeña lesión de estirpe lipomatosa en el borde anterior del arco posterior de la séptima costilla derecha, mide 15 mm. Tiroides disminuida de tamaño. Reservorio de quimioterapia en la región pectoral derecha, con extremo distal en vena cava superior. Ya no se observa la colección líquida en el plano muscular posterolateral de la pared torácica a derecha. Hernia hiatal por deslizamiento.
IMPRESIÓN: Examen sin signos de diseminación intratorácica de su primario conocido.